TC DE TÓRAX
HALLAZGOS: Reservorio de quimioterapia en la región pectoral derecha con extremo distal insinuado en aurícula derecha. Árbol traqueo-bronquial principal permeable. Se aprecia desaparición de la mayoría de las lesiones nodulares sólidas pulmonares, identificando pequeñas lesiones quísticas en algunos sitios de los implantes secundarios previamente descritos, de 8 mm en el segmento posterior del lóbulo superior derecho (imagen 137), de 7 mm en el segmento basal medial del lóbulo inferior izquierdo (imagen 204) y de 4 mm en el segmento ápicoposterior del lóbulo superior izquierdo (imagen 107). Disminución de tamaño de la lesión nodular en el segmento posterior del lóbulo superior derecho (imagen 114), mide 5 mm (previo 13 mm). Tenues áreas de vidrio esmerilado en el segmento medial del lóbulo medio. No se identifica focos de condensación, derrame pleural ni neumotórax. Significativa disminución de tamaño de la masa de partes blandas supraclavicular y cervical inferior izquierda, mide 6 x 4,5 x 3 mm (previamente 11 x 7 x 7 cm). Esta no determina un efecto de masa significativo ni tampoco infiltra los vasos adyacentes. Significativo menor tamaño de la lesión de mediastino posterior que cctualmente se observa como una imagen de partes blandas en la región posterior de la pared del esófago subcarinal de 8 mm de grosor. La lesión retrocrural se observa de menor tamaño y parcialmente delimitada, mide 12 mm en el eje menor. Corazón de tamaño normal. Pericardio sin alteraciones. No se observa linfonodos mediastínicos aumentados de tamaño. Esqueleto torácico sin lesiones traumáticas ni infiltrativas evidentes.
IMPRESIÓN DIAGNÓSTICA: Disminución significativa de la enfermedad metastásica previamente descrita, caracterizada por desaparición de la mayoría de los implantes pulmonares y disminución de tamaño de las masas supraclavicular y mediastínica.